Tomografía computada de tórax
Hallazgos: Artefactos de movimiento que limitan parcialmente la evaluación. Árbol traqueobronquial principal permeable. Tubo endotraqueal a 40 mm. Ascenso moderado del aspecto posterior del hemidiafragma derecho, sin cambios. Persisten las atelectasias de ambos lóbulos inferiores. Derrame pleural bilateral leve algo mayor a derecha. En control actual se observa discreto aumento del derrame a izquierda. Ya no son evidentes las opacidades en vidrio esmerilado del segmento apical izquierdo. El tronco de la arteria pulmonar mide 36 mm de diámetro. Corazón de tamaño normal. No se observa derrame pericárdico. Adenopatías cervicales inferiores izquierdas de hasta 13 mm en el eje axial menor. No se observa linfonodos mediastínicos aumentados de tamaño. Adenopatía de 7 mm en la cadena mamaria interna derecha. Cuerpo extraño en la base pulmonar derecha (proyectil), sin cambios. Esqueleto torácico sin lesiones traumáticas ni infiltrativas evidentes. Catéteres venosos yugular y subclavio izquierdos, con extremo distal en vena innominada. Catéter venoso yugular derecho con extremo distal en vena cava superior. Sonda enteral avanzada al abdomen.
Impresión: Derrame pleural bilateral, de discreta mayor cuantía a izquierda. Persisten las atelectasias de ambos lóbulos inferiores. Adenopatías cervicales inferiores izquierdas y en cadena mamaria interna derecha. Resto del estudio sin cambios.